Tomografía computada de tórax

Hallazgos:
Árbol tráqueo-bronquial principal permeable. Secreciones en tercio inferior de la tráquea. Grandes vasos mediastínicos de trayecto y calibre normal. Placa de ateroma parcialmente calcificada en el origen de la arteria subclavia izquierda que determina estenosis menor del 50% de diámetro del lumen. Placas de ateroma calcificadas aórticas. Pulmones bien insuflados, sin imágenes de condensación ni nódulos sospechosos. Pequeño nódulo calcificado basal derecho, benigno. Cisura accesoria en el lóbulo superior izquierdo, como variante anatómica. No se observa derrame pleural ni neumotórax. No se observa linfonodos mediastínicos aumentados de tamaño. Corazón de tamaño normal. Calcificaciones coronarias. Hernias diafragmáticas posteriores, con contenido adiposo, sin signos de complicación. Sin lesiones óseas de carácter agresivo.

Impresión:
Ateromatosis aortocoronaria y de troncos supraaórticos.